Tomografía computada de tórax

Hallazgos:
Grandes vasos mediastínicos de calibre y trayecto normal. Atelectasia completa del lóbulo medio, sin lesión obstructiva en el bronquio lobar ni los bronquios segmentarios, con una imagen nodular calcificada y bronquiectasias en su espesor. Nódulos pulmonares bilaterales nodulares, calcificados. Nódulo de 10 mm de diámetro en el segmento apical del LSD, poligonal, de aspecto ciactricial (bordes cóncavos y bronquiectasias por tracción). Bronquiectasias cilíndricas y aumento del grosor de las paredes bronquiales asociado a patrón de atenuación en mosaico heterogéneo, en el lóbulo inferior derecho, con disminución de los vasos sanguíneos. No se observa linfonodos mediastínicos aumentados de tamaño. No se observa derrame pleural ni neumotórax. Corazón de tamaño normal, sin derrame pericárdico. Espondilosis dorsal.

Impresión:
Atelectasia cicatricial del lóbulo medio. Nódulos pulmonares bilaterales calcificados, de aspecto benigno. Nódulo pulmonar del lóbulo superior derecho, de aspecto cicatricial. Se sugiere controlar. Patrón en mosaico compatible con enfermedad de la vía aérea (bronquiolitis constrictiva)